TC DE TÓRAX

DESCRIPCIÓN DE HALLAZGOS:
Árbol traqueo-bronquial principal permeable. Se observa un tenue aumento de la atenuación en mosaico difuso, asociado a discreto engrosamiento septal lineal de los lóbulos inferiores. No se observa focos de condensación ni nódulos pulmonares mayores de 4 mm. Atelectasias subsegmentarias del lóbulo medio. Derrame pleural marginal derecho estaba presente en el estudio previo. Linfonodos normal en su región media y Corazón de tamaño normal, persiste leve derrame pericárdico. Ateromatosis coronaria. Grandes vasos mediastínicos de trayecto y calibre normal. Tronco arterial pulmonar de calibre normal, mide 29 mm. Ateromatosis cálcica del arco aórtico y aorta descendente. Linfonodos mediastínicos paratraqueales inferiores y subcarinales de hasta 13 mm, sin cambios. Esqueleto torácico sin lesiones traumáticas ni destructivas. Nódulo sólido heterogéneo en el lóbulo tiroideo derecho de 22 mm. Nódulo calcificado de 3 mm a nivel del istmo. Reservorio de quimioterapia en la región pectoral derecha con catéter con extremo distal en vena cava superior.

IMPRESIÓN:
Derrame pleural marginal derecho. Leve derrame pericárdico. Nódulo tiroideo derecho. Ateromatosis aortocoronaria.